Informe de TC de tórax

Hallazgos:
Vía aérea principal permeable. No han aparecido nódulos sospechosos. No se identifican focos de condensación, derrame pleural ni neumotórax. Corazón de tamaño normal. No se identifica derrame pericárdico. Grandes vasos mediastínicos calibre normal. Vena cava superior izquierda persistente y ausencia de vena innominada. Leve ateromatosis aórtica sin cambios. No se observan linfonodos mediastínicos aumentados de tamaño. No han aparecido lesiones óseas destructivas. Persiste esclerosis de las plataformas superior de T6 e inferior de T9, cambios degenerativos dorsales y fractura consolidada clavicular derecha sin cambios.

Impresión diagnóstica:
Examen sin evidencias de diseminación torácica del primario conocido.